Tomografía computada de tórax

Descripción de hallazgos:
Vía aérea principal permeable. No se observa focos de condensación. Banda atelectásica en el lóbulo medio. Sin nódulos mayores de 5 mm. Trazas de enfisema centrolobulillar. Grandes vasos mediastínicos permeables. Dilatación de la aorta ascendente, mide 42 mm. También está dilatado el tronco arterial pulmonar, mide 33 mm. Placas de ateroma parcialmente calcificadas parietales en aorta descendente. Corazón de tamaño normal, no se observa derrame pericárdico. Calcificaciones en arterias coronarias. Linfonodos mediastínicos e hiliares de tamaño normal. Reservorio de quimioterapia subcutáneo pectoral derecho con extremo de catéter en vena cava superior. Sin lesiones óseas de carácter agresivo. Muy pequeño nódulo hipodenso tiroideo izquierdo.

Impresión:
Sin evidencias de diseminación secundaria. Signos de hipertensión pulmonar. Dilatación de la aorta ascendente. Ateromatosis aortocoronaria.